TC de tórax
Descripción de hallazgos: Artefacto por movimiento respiratorio, que degrada la calidad del estudio. Vía aérea principal permeable, con algunas secreciones en la tráquea y bronquio fuente izquierdo. Enfisema pulmonar paraseptal y centrolobulillar moderado a severo. Compromiso intersticial pulmonar bilateral caracterizado por bronquiolectasias por tracción, vidrio esmerilado y retículo de predominio periférico y mayor hacia las bases. No se identifica nódulos sospechosos. No se observa derrame pleural. Grandes vasos de calibre conservado, el tronco arterial pulmonar mide 24 mm. Calcificaciones parietales aórticas y en el origen de los troncos supraaórticos. Aumento de tamaño del VI. Extensas calcificaciones en arterias coronarias y stent en arterias DA y rama intermedia. No se observa derrame pericárdico. Linfonodos mediastínicos prevasculares, paratraqueales superiores e inferiores bilaterales y subcarinales aumentados de tamaño hasta 12 mm. Tiroides heterogénea. Pequeña hernia hiatal por deslizamiento. Esqueleto torácico sin lesiones infiltrativas. Cálculos calcificados en el lumen vesicular. Calcificaciones vasculares renales bilaterales.
Impresión: Extenso enfisema y fibrosis pulmonar. Dilatación ventricular izquierda. Ateromatosis aortocoronaria. Adenopatías mediastínicas. Colelitiasis.